TOMOGRAFÍA COMPUTADA DE TÓRAX
HALLAZGOS: Tráquea y bronquio principal permeable. No se obtiene contraste adecuado de la arteria pulmonar y sus ramas. En el LID se observa tenues defectos de lleno en ramas segmentarias, sospechosos de trombo. En el segmento basal posterior del LID se identifican dos focos de condensación periféricos en cuña, sin broncograma aéreo, compatibles con focos de infarto. No se observan lesiones en el pulmonares sospechosas de neoplasia. No se observa derrame pleural. Cámaras cardíacas de tamaño normal. Pericardio fino. Tronco de la arteria pulmonar de calibre normal
IMPRESIÓN: Imagen sospechosa de tromboembolia pulmonar segmentaria. Focos de condensación pulmonar periférica compatibles con infarto o hemorragia alveolar.